TC DE TÓRAX
DESCRIPCIÓN DE HALLAZGOS: Árbol traqueo-bronquial principal permeable. Pulmones sin imágenes de condensación. Los nódulos de 3 mm en el segmento superior del LID (Imagen 129), nódulo de 5 mm en el LM (Imagen 192) y dos de 3 mm (Imagen 224 y 247) en el segmento basal anteromedial del LII, no han variado de tamaño. No han aparecido nuevos nódulos pulmonares. Superficies pleurales y pericardio sin alteraciones. Corazón de tamaño normal. Grandes vasos mediastínicos de trayecto y calibre normales. No se observa linfonodos mediastínicos aumentados de tamaño. Esqueleto torácico sin lesiones traumáticas ni destructivas evidentes.
IMPRESIÓN DIAGNÓSTICA: Pequeños nódulos pulmonares bilaterales, de carácter indeterminado, sin cambios.